DESCRIPCIÓN DE HALLAZGOS:
Tráquea y bronquios de calibre normal, permeables. Bandas lineales pleuroparenquimatosas en lóbulo superior derecho. Algunas bronquiolectasias cilíndricas por tracción. Granulomas calcificados cicatriciales de hasta 13 mm en lóbulo superior derecho asociados. Pequeño granuloma calcificado subpleural en lóbulo inferior de 3 mm. Estos hallazgos descritos no evidencian variación. No se han agregado áreas de condensación ni lesiones nodulares pulmonares. Discreto rellene bronquiolar en segmentos del lóbulo superior y en segmento superior del lóbulo inferior derechos, sin cambios. Leve enfisema paraseptal bilateral, sin variación. No se ha agregado derrame pleural. Corazón de tamaño normal. Calcificación en arterias coronarias. Arteria pulmonar de calibre conservado. Aorta calibre y trayecto normales, con placa ateroma calcificadas en las paredes. Calcificaciones en troncos vasculares supraaórticos. Lipomatosis mediastínica como variante. Linfonodos calcificados cicatriciales en mediastino. No se han agregado adenopatías. No se identifican lesiones óseas destructivas. Colelitiasis visible en cortes abdominales visibles. Nódulos en relación a glándulas suprarrenales de hasta 14 mm. con características sugerentes de adenoma

IMPRESIÓN:
Bandas lineales pleuro-parenquimatosas asociado a granulomas calcificados pulmonares derechos, de predominio en el lóbulo superior, de carácter cicatricial. No evidencia variación respecto del control previo. Persisten signos de bronquiolitis pulmonar derecho sin cambios. Colelitiasis. Adenomas suprarrenales